TC DE TÓRAX
HALLAZGOS: Árbol tráqueo-bronquial principal permeables. Opacidades centrolobulillares de lóbulos superiores sugerentes de bronquiolitis respiratoria. Nódulo sólido pulmonar ubicado en el segmento superior del lóbulo inferior derecho (imagen 105), ovalada de contornos lisos, mide 7 mm en su eje mayor. Superficies pleurales y pericardio sin alteraciones. No se observa derrame pleural. Corazón de tamaño normal. Grandes vasos mediastínicos de trayecto y calibre conservados. Ateromatosis cálcica aórtica. Hernia hiatal por deslizamiento, la cual contiene gran parte de cuerpo y fondo gástricos. Se identifican dos lesiones focales hepáticas hipodensas en el segmento VI, ambos mide 16 mm aproximadamente, las que presentan realce aparente en la periferia. Quiste renal izquierdo Esqueleto torácico sin lesiones traumáticas ni infiltrativas evidentes.
IMPRESIÓN DIAGNÓSTICA: Nódulo pulmonar de naturaleza indeterminada, se sugiere controlar con tomografía computada en tres a seis meses. Lesiones focales hepáticas, que se sugiere caracterizar con tomografía o resonancia. Hernia hiatal. Ateromatosis cálcica aortica.